Hallazgos: Árbol traqueo bronquial principal permeable. Pequeños traqueoceles posterolaterales derechos. Menor volumen pulmonar bilateral. No se observa focos de condensación. Enfermedad pulmonar difusa, caracterizada por opacidades reticulares, tenue vidrio esmerilado y bronquiectasias y bronquiolectasias por tracción, de predominio periférico, mayor en lóbulos inferiores y con áreas de compromiso peribroncovascular. Impresiona existir leve progresión del compromiso respecto a las imágenes previas. No se observa panalización como rasgo predominante. Áreas de parénquima pulmonar de menor densidad y con menor número de estructuras vasculares en el lóbulo inferior izquierdo, posiblemente por atrapamiento aéreo. Dos nódulos pulmonares completamente calcificados de 10 y 11 mm en el lóbulo inferior izquierdo, benignos. Suturas metálicas en la periferia del lóbulo medio y lóbulo inferior derecho. No se observa derrame pleural ni neumotórax. Mínimo neumomediastino izquierdo, en la región paracardiaca, ya descrito en exámenes previos. Tronco de la arteria pulmonar aumentado de calibre hasta 32 mm. Corazón de tamaño normal. No se observa derrame pericárdico. Calcificaciones en arterias coronarias. Linfonodos mediastínicos levemente aumentados de tamaño hasta 11 mm. Pequeña hernia hiatal por deslizamiento. Focos de adelgazamiento parenquimatoso renales bilaterales, de aspecto cicatricial.
Impresión: Enfermedad pulmonar difusa con fibrosis, concordante con diagnóstico de referencia, que impresiona con leve progresión respecto a estudio previo. Dilatación del tronco de la arteria pulmonar, sugerente de hipertensión pulmonar. Ateromatosis cálcica de arterias coronarias.